TC de tórax
Descripción de hallazgos: Árbol tráqueo-bronquial principal permeable. Grandes vasos mediastínicos de trayecto y calibre normal. Pulmones bien insuflados. Derrame pleural bilateral moderado. A izquierda presenta algunos bordes convexos y disposición antigravitatoria sugerente de loculaciones. Atelectasia de los segmentos basales posteriores bilateral. A izquierda se agrega pequeño foco de condensación basal posterior. No se observa linfonodos mediastínicos aumentados de tamaño. Corazón de tamaño normal. En relación el 2ª espacio intercostal anterior derecho se observa una colección de 32 x 17mm. con una densidad de 6 UH. de pared no evaluable. Sonda enteral avanzada a abdomen. Placa y tornillo de fijación en cuerpo vertical cervical bajo. Incidentalmente se observa nódulo tiroideo derecho de 7mm. Incurvación escoliotica dorsolumbar de convexidad derecha
Impresión diagnóstica: Derrame pleural derecho, asociado a atelectasia pasiva de los segmentos posteriores. Derrame pleural izquierdo con signos de loculación. Condensación de segmentos basales del lóbulo inferior izquierdo. Colección en pared torácica en 2ª espacio intercostal derecho. Nódulo tiroideo derecho.